TC DE TÓRAX

HALLAZGOS:
Se logra adecuada opacificación de arteria pulmonar y sus ramas segmentarias. Existen defectos de llenado luminales ocupando las arterias para los segmentos anterior y posterior del lóbulo superior derecho. Arteria pulmonar a nivel de la bifurcación de calibre normal (26 mm). Cámaras cardiacas de tamaño normal, con relación VD/VI menor a 1, sin desviación septal. Calcificaciones de los planos valvulares. Grandes vasos mediastínicos de trayecto y calibre normales, con placas de ateroma calcificadas parietales. Árbol tráqueo-bronquial principal permeable. Pulmones regularmente insuflados, sin imágenes de condensación. Nodulo calcificado de 5 mm en el segmento apical del lóbulo superior derecho. No se observa derrame pleural. Linfonodos pretraqueales, carinales mediastínicos de hasta 5 mm de diámetro menor. Hernia hiatal. Importantes cambios degenerativos asociados a acentuación de la cifosis dorsal.

IMPRESIÓN DIAGNÓSTICA:
TEP segmentario anterior y posterior del LSD, sin signos de sobrecarga ventricular derecha. Enfermedad ateromatosa de la aorta torácica y sus ramas cervicales. Hernia hiatal.